Hallazgos: Tubo de drenaje pleural con trayecto intracisural, con extremo distal en situación parahiliar izquierda. Discreto enfisema de las partes blandas de la pared torácica en relación al sitio inserción del tubo pleural. Leve a moderado neumotórax izquierdo, con atelectasias subsegmentarias del segmento basal posterior del lóbulo inferior izquierdo y de la língula. Asocia derrame pleural izquierdo laminar. Árbol traqueo-bronquial principal permeable. No se observan imágenes de condensación ni nódulos pulmonares sospechosos. Nódulo calcificado en lóbulo superior derecho de 3 mm, benigno. Pericardio sin alteraciones. Grandes vasos mediastínicos de calibre y trayecto conservados. Escasas placas calcificadas en aorta descendente. Corazón de tamaño normal. No se identifican adenopatías mediastínicas ni axilares. Esqueleto torácico sin lesiones de aspecto destructivo ni infiltrativo evidentes.
Impresión: Leve a moderado neumotórax izquierdo. Derrame pleural izquierdo laminar. Leve ateromatosis aórtica.